Hallazgos: Árbol tráqueo-bronquial principal permeable. Presencia de retículo de distribución subpleural, sin un predominio ápico-basal evidente. Se asocia este hallazgo a bronquiolectasias y bronquiectasias por tracción. No se identifica panal. No se observa imágenes de condensación. No se observa nódulos pulmonares sospechosos. No se identifica derrame pleural. Corazón de tamaño normal. Grandes vasos mediastínicos de trayecto y calibre conservado. Ateromatosis aórtica, coronaria y de vasos supraaórticos. No se observa linfonodos mediastínicos mayores a 10 mm. No se observa lesiones óseas traumáticas ni destructivas en el esqueleto óseo torácico. Pequeñas hernias diafragmáticas tipo Bochdalek bilaterales, con protrusión de contenido adiposo.
Impresión: Signos de enfermedad pulmonar difusa con elementos de fibrosis, con patrón de posible UIP. Ateromatosis aórtica, coronaria y de vasos supraaórticos.